Antecedentes: CA pulmonar operado.
Hallazgos: Lobectomía inferior izquierda. No se observan focos de condensación. Pequeña opacidad nodular de 3 mm en LSI (imagen 49). Superficies pleurales normales, sin derrame. Grandes vasos del mediastino de trayecto y calibre conservado. Corazón de tamaño normal. Leve cantidad de líquido pericárdico. No se observan adenopatías hiliares o mediastínicas. No se identifican lesiones óseas.
Impresión: Cambios quirúrgicos en el pulmón izquierdo. Pequeño nódulo en el LSI de naturaleza indeterminada.